Hallazgos: Tráquea y bronquios principales permeables. Nódulo sólido peribroncovascular de contornos irregulares, que mide 11 x 9 x 13 mm, localizado en el segmento anterior del lóbulo superior derecho (Imagen 94). Nódulo sólido de 5 mm en el segmento basal lateral del lóbulo inferior izquierdo (Imagen 195). Otros nódulos sólidos menores a 4 mm. Trazas de enfisema centrolobulillar en lóbulos superiores. Mosaico de perfusión pulmonar bilateral. No se observa foco de condensación ni derrame pleural. Pericardio sin alteraciones. Cardiomegalia. Calcificaciones de la válvula aórtica. Aumento del calibre del tronco arterial pulmonar, de hasta 34 mm. Aorta de calibre conservado. Ateromatosis parcialmente calcificada aórtica, coronaria y de los vasos supraaórticos. Linfonodos mediastínicos de tamaño conservado. No se observan lesiones óseas traumáticas ni destructivas. Cambios degenerativos de la columna dorsal. Aumento de tamaño del lóbulo tiroideo derecho. Hernia hiatal con contenido adiposo. Esteatosis hepática difusa. Divertículos de colon, sin signos de complicación.
Impresión: Nódulos pulmonares sólidos, con nódulo dominante en LSI, se sugiere control en 3 meses. Trazas de enfisema pulmonar. Cardiomegalia. Aumento de calibre de tronco arterial pulmonar sugerente de Ateromatosis aortocoronaria.